TC de tórax

Descripción de hallazgos:
En el territorio vascular pulmonar no se observan defectos de llene que sugieran tromboembolismo. El tronco de la arteria pulmonar principal mide 26 mm. Corazón levemente aumentado de tamaño con una relación ventrículo derecho-ventrículo izquierdo menor de uno. Aorta torácica de calibre conservado. Placas de ateroma en el cayado aórtico y en arterias coronarias. Moderado engrosamiento bronquial bilateral y engrosamiento de septos interlobulillares en las regiones basales. Opacidades en vidrio esmerilado bilateral de distribución preferentemente central, peribronquial. Leve enfisema pulmonar centrolobulillar en los lóbulos superiores. Leve derrame pleural bilateral mayor a derecha. Linfonodos mediastínicos levemente aumentados de tamaño. Pequeña hernia hiatal por deslizamiento.

Impresión diagnóstica:
Examen negativo para tromboembolismo pulmonar. Hallazgos tomográficos de edema pulmonar. Leve derrame pleural bilateral. Ateroesclerosis aórtica y coronaria.